Hallazgos: Tráquea y bronquio principal izquierdo permeable. mínima retracción del tercio distal de la tráquea a derecha. Masa pulmonar del lóbulo superior derecho con extensión desde el ápice al hilio derecho sin un franco plano de clivaje con la pleura, que amputa el bronquio segmentario del lóbulo superior . Otra lesión de similares características de aproximadamente 22 mm en el segmento anterior de lóbulo inferior derecho que impresiona corresponder a metástasis determina atelectasia subsegmentaria del segmento anterior del lóbulo inferior derecho. Adenopatías mediastínicas en los grupos paratraqueales bilaterales, subcarinales e hiliares bilaterales. Adenopatías axilares. Leve cuantía de derrame pleural derecho. Corazón de tamaño normal. Grandes vasos mediastínicos de trayecto y calibre normales. Leve Ateromatosis cálcica de la aorta y de las arterias coronarias Esqueleto torácico sin lesiones traumáticas ni infiltrativas evidentes.
Impresión: Masa pulmonar de lóbulo superior derecho, compatible con neoplasia primaria pulmonar, con extensión desde ápice al hilio derecho, asociada a múltiples adenopatías mediastínicas, hiliares y axilares bilaterales. Lesión secundaria pulmonar en el lóbulo inferior derecho de aspecto metastásico. Atelectasias subsegmentaria del segmento anterior del lóbulo inferior derecho. Leve derrame pleural derecho.